HALLAZGOS: Tráquea y bronquios fuentes permeables. Grandes vasos mediastínicos de calibre y trayecto conservado. Calcificaciones de las arterias coronarias y aorta a nivel del arco aórtico y aorta descendente. Pulmones bien insuflados. No se observan condensaciones ni nódulos. Corazón de tamaño normal. La pared del tracto de salida del VD se observa en estrecho contacto con la cortical posterior del extremo distal del cuerpo esternal. No se observan linfonodos mediastínicos aumentados de tamaño en este examen.
IMPRESIÓN: Ateromatosis cálcica de la aorta. Calcificación de arterias coronarias.